TC DE TÓRAX

HALLAZGOS:
Árbol traqueo-bronquial principal permeable. Pulmones adecuadamente insuflados, sin imágenes de condensación. Se observa nódulo en segmento basal del lóbulo inferior derecho, que mide 4 mm, sin cambios respecto a estudio previo (imagen 204). Superficies pleurales y pericardio sin alteraciones. Corazón de tamaño normal. Grandes vasos mediastínicos de trayecto y calibre normales. No se observan linfonodos mediastínicos aumentados de tamaño. Esqueleto torácico sin lesiones traumáticas ni infiltrativas evidentes. Espondilosis dorsal. Catéter de reservorio en región pectoral derecha, con extremo distal en vena cava superior.

IMPRESIÓN:
Nódulo en lóbulo inferior derecho, sin cambios respecto a examen previo.